TC de tórax

Descripción de hallazgos:
Vía aérea principal permeable. Ascenso del hemidiafragma derecho. Minimo hidroneumotorax derecho, con disminución de la cuantía del componente líquido, con un lóculo hacia el aspecto póstero - basal del lóbulo medio. Esto se acompaña de parcial reexpansión del lóbulo medio y del segmento posterior del lóbulo superior derecho, persistiendo la atelectasia completa del lóbulo inferior derecho y bandas atelectásicas en el segmento superior y basal posterior del lóbulo inferior izquierdo. Leve enfisema centro - lobulillar en ambos lóbulos superiores. Corazón aumentado de tamaño, sin cambios respecto a examen previo. Dilatación de aorta ascendente a 45 mm. Aneurisma de 54 mm del aspecto lateral izquierdo del istmo aortico con trombo mural adosado Ateromatosis calcificada de aorta y sus ramas supraaórtica y coronarias. Dilatación del tronco de la arteria pulmonar de 38 mm. Linfonodos paratraqueales inferiores bilaterales, subcarinales e hiliares bilaterales aumentados de tamaño, con calcificaciones en su interior, que miden hasta 17 mm. Cambios degenerativos de la columna cérvico - dorsal. Tubos de drenaje pleurales derechos ingresando por flanco derecho, con sus extremos distales en el ápice pulmonar y el tercio medio, respectivamente.

Impresión diagnóstica:
Leve hidroneumotórax derecho, con lóculo en el aspecto póstero - basal del lóbulo medio. Aneurisma con trombo mural del istmo aortico, dilatación aorta ascendente. Condensación y atelectasia bibasal, en regresión parcial respecto a examen previo. Enfisema pulmonar leve. Signos de hipertensión pulmonar. Adenopatías mediastínicas. Ateromatosis cáalcificada aortocoronaria.